Hallazgos: Árbol traqueo bronquial principal permeable, con algunas secreciones en su pared. Tubo endotraqueal de situación baja con extremo distal a 18 mm de la carina. Vía venosa yugular derecha con extremo distal en vena cava superior. Catéter de doble lumen con trayecto carotideo común izquierdo con extremo distal en cayado aórtico. Sonda enteral con extremo distal a nivel gástrico. Atelectasia de gran parte de los lóbulos inferiores, de menor cuantía que en examen previo. Pequeña imagen quística en el lóbulo superior derecho, sin cambios. Derrame pleural bilateral de mayor cuantía que en examen previo, mayor a derecha. Superficies pleurales y pericardio sin alteraciones. Corazón de tamaño normal. Grandes vasos mediastínicos de trayecto y calibre normales. No se observa linfonodos mediastínicos aumentados de tamaño. Nódulo solido en región mamaria derecha, bien delimitado, inespecífico, sin cambio de tamaño. Incurvación escoliótica de columna dorsal de convexidad derecha.
Impresión: Atelectasia de los lóbulos inferiores. Derrame pleural bilateral, de mayor cuantía. Catéter izquierdo con trayecto carotídeo. Resto sin variaciones.